TC DE TÓRAX
DESCRIPCIÓN DE HALLAZGOS: Árbol traqueo-bronquial principal permeable. Pulmones sin imágenes de condensación. Persiste sin cambios la opacidad nodular subpleural en el lóbulo superior derecho (imagen 125), con aspecto de linfonodo intrapulmonar. No se observa otros nódulos pulmonares mayores de 4 mm. No se aprecia derrame pleural. Corazón de tamaño normal. Grandes vasos mediastínicos de trayecto y calibre normales. No se observa linfonodos mediastínicos aumentados de tamaño. Esqueleto torácico sin lesiones traumáticas ni destructivas. Reservorio de quimioterapia en el espesor del tejido celular subcutáneo en región pectoral superior derecha, con extremo distal de su catéter en vena cava superior. Pequeña hernia hiatal por deslizamiento.
IMPRESIÓN: Examen sin evidencias de diseminación torácica de enfermedad de base.